Informe de TC de tórax
Hallazgos: El tronco de la arteria pulmonar mide 22mm. En el extremo distal de la rama derecha de la arteria pulmonar, interlobar, segmentarias ipsilaterales y en la arteria lobar superior izquierda se identifican defectos de llene compatibles con trombo. Corazón de tamaño normal. Relación VD/VI menor a 1. Aorta de trayecto y calibre normal. Árbol tráqueo-bronquial principal permeable. Múltiples nódulos pulmonares derechos, el de mayor tamaño se ubica en el segmento apical del lóbulo inferior, mide 4 mm. No se identifican focos de condensación. Bandas atelectásicas bibasales. No se observa derrame pleural ni neumotorax.. Adenopatías hiliares derechas, mediastínicas y supraclaviculares bilaterales. Diverticulo esofágico cervical lateral izquierdo. Pequeño nódulo tiroideo izquierdo. Lesiones focales hepáticas.
Impresión: Tromboemolismo pulmonar agudo bilateral. Adenopatías hiliares derechas, mediastínicas y supraclaviculares. Nódulos pulmonares derechos, de aspecto indeterminado.